HALLAZGOS: Árbol traqueobronquial principal permeable. Enfisema centrolobulillar y paraseptal leve. Parénquima pulmonar sin imágenes de condensación ni nódulos sospechosos. Algunos nódulos calcificados pequeños de aspecto benigno (Imágenes 195, 201 y 260). Superficies pleurales y pericardio sin alteraciones. Corazón de tamaño normal. Grandes vasos mediastínicos de trayecto y calibre normales. No se observa linfonodos mediastínicos aumentados de tamaño. Tiroides aumentado de tamaño y contorno lobulado.
IMPRESIÓN: Enfisema leve. Bocio.